TC DE TÓRAX

HALLAZGOS:
Tráquea y bronquios principales permeables, de paredes engrosadas en forma difusa. Tráquea con morfología "en vaina de sable", con escasas secreciones. Enfisema paraseptal sustancial y centrolobulillar destructivo avanzado bilateral. Nódulos calcificados bilaterales, benignos. Nódulo sólido de 3 mm de la língula. No se identifica nódulos de carácter sospechoso. No se observan focos de condensación. Placas pleurales calcificadas a izquierda, las de mayor tamaño en el segmento basal posterior del lóbulo inferior, sin compromiso de la pleura mediastínica o diafragmática. No se observa derrame. Corazón de tamaño normal. Calcificaciones coronarias. Pericardio fino. Tronco de la arteria pulmonar mide 31 mm. Dilatación de la aorta ascendente, mide 44 mm de diámetro mayor y del istmo aórtico hasta 42 mm. Ateromatosis aórtica. No se observan linfonodos aumentados de tamaño. Esqueleto tóracico sin lesiones traumáticas ni destructivas. Pequeña hernia hiatal por deslizamiento. Colecistolitiasis. Dilatación de los segmentos visibles de la aorta abdominal infrarrenal, mide 44 mm.

IMPRESIÓN:
Enfisema pulmonar extenso. Ateromatosis aortocoronaria. Dilatación de la aorta en segmentos ascendente, istmo e infrarrenal. Dilatación del tronco de la arteria pulmonar. Placas pleurales calcificadas izquierdas. Pequeña hernia hiatal. Colelitiasis.